TC de tórax

Hallazgos:
Arbol traqueobronquial principal permeable. En el parénquima pulmonar se comprueba compromiso difuso caracterizado por enfisema de distribución centroacinar y paraseptal preferentemente en lóbulo superiores, bronquiectasias por tracción y opacidades reticulares gruesas corticales en ambos lóbulos inferiores. Hay pequeñas áreas de panalización aisladas corticales en segmentos anteriores de lóbulos superiores y posterior del lóbulo inferior derecho. Arteria pulmonar de calibre normal. Aorta torácica con calcificaciones parietales, calibre conservado. Abundantes calcificaciones coronarias. No observo derrame pleural ni pericárdico. Se observa pequeños nódulos lineales en el plano cisural menor derecho, cuyo diámetro no supera los 4 mm.

Impresión:
Enfermedad pulmonar difusa compatible con enfisema asociado a incipiente fibrosis, entidad vinculada al hábito tabáquico. Pequeños nódulos pulmonares de aspecto tomográfico benigno. Ateromatosis aortocoronaria.